Tomografía computada de tórax

Hallazgos:
Árbol traqueo- bronquial principal permeable. Opacidad nodular sólida alargada de 16 mm x 7 mm y bandas parenquimatosas retráctiles en segmento apical de LSD, en relación a material de sutura. Nódulo en vidrio esmerilado de 8 mm en segmento anterior de LSI (117). Nódulos de morfología triangular, subpleural en LSD y en la cisura menor, compatibles con linfonodos intrapulmonares. Retículo y vidrio esmerilado en el aspecto posterior y medial de los lóbulos inferiores, sin panalización, con mínima dilatación bronquial. No se observa derrame pleural ni pericárdico. Corazón de tamaño normal. Tronco de la arteria pulmonar mide 23 mm. Arco aórtico con ateromatosis cálcica. Aorta descendente torácica con ateromatosis parcialmente calcificada. Linfonodos mediastínicos, hiliares y axilares menores de 10 mm. Tiroides de tamaño normal, presenta nódulo hipodenso de 12 mm en lóbulo izquierdo. Acuñamiento del cuerpo vertebral T12.

Impresión:
Nódulo en vidrio esmerilado en LSD, de aspecto indeterminado, se sugiere controlar en 6 a 12 meses. Signos de enfermedad pulmonar intersticial con patrón indeterminado para neumonía intersticial usual. Cambios cicatriciales en LSD. Ateromatosis aórtica. Nódulo tiroideo izquierdo. Acuñamiento de T12.